TC de tórax
Hallazgos: Árbol traqueo-bronquial principal permeable. No se observan imágenes de condensación. Se observa leve retículo subpleural en zonas de declive secundario a hipoinsuflación. Bandas atelectásicas subsegmentarias basales izquierdas. Nódulo en LSI (imagen 41) sin cambios. No han aparecido nuevos nódulos Superficie pleural y pericárdica sin alteraciones. Silueta cardíaca de tamaño normal. Grandes vasos mediastínicos de calibre y trayectos conservados. Calcificaciones parietales en arco aórtico y aorta descendente. Linfonodo paraaórtico de 10 mm, sin cambios significativos respecto a examenes previos Tiroides aumentada de tamaño. Esqueleto óseo con leves cambios degenerativos.
Impresión: Bocio, nódulo indeterminado pulmonar estable, adenopatía preaórtica. Examen sin cambios significativos respecto a examen previo.